TC de tórax
Hallazgos: Vía aérea principal permeable, con secreciones en la tráquea. Aumento de grosor de las paredes bronquiales y bronquiectasias cilíndricas bilaterales. Persisten las imágenes de impactación mucosa de bronquios segmentarios y subsegmentarios. Numerosas densidades centrolobulillares con configuración en árbol en brote en ambos lóbulos superiores (incluida língula) y lóbulo medio. En la língula se asocia a pequeños focos de condensación lobulillar, algo menos destacados que en estudio previos. Cavidad con contenido aéreo en el lobulo superior derecho, de 11 mm de diametro, con pared lisa de 2-3 mm de espesor, aparentemente comunicada a via aérea. Superficies pleurales lisas. No hay derrame pleural. Corazón de tamaño normal. Leve derrame pericárdico. Grandes vasos del mediastino de calibre normal. No se observan linfonodos mediastínicos mayores a 10 mm. Espondilosis dorsal. No se observan lesiones óseas destructivas. Cicatrices renales derechas.
Impresión diagnóstica: Patología de la vía aérea caracterizada por engrosamiento parietal, impactaciones mucosas, densidades centrolobulillares y pequeñas cavidades aéreas, hallazgos compatibles con enfermedad infecciosa de la vía aérea, similar a lo observado en el estudio anterior. Sus características plantean la posibilidad de infección por Micobacteria no TBC.